Tomografía computada de tórax
Hallazgos: Pulmones hipoinsuflados. Vía aérea principal traqueobronquial permeable. Bronquio hacia el lóbulo inferior izquierdo con secreciones endobronquiales, con atelectasia de dicho lóbulo. Opacidad nodular en el segmento anterior del lóbulo superior derecho de 20mm, con calcificación central, y borde en vidrio esmerilado, parcialmente delimitado. No observo condensaciones. Moderado derrame pleural bilateral, de densidad líquida, sin engrosamientos pleurales. Atelectasia segmentaria basal posterior derecha y del lóbulo inferior izquierdo asociado al derrame. Grandes vasos y vasos supraaórticos permeables. Tortuosidad de aorta y tronco braquiocefálico derecho. El tronco de la pulmonar mide 33 mm. Moderado derrame pericárdico. Cardiomegalia a expensas de aurícula izquierda, mide hasta 62mm en eje cardiaco. Linfonodos calcificados mediastínicos, el de mayor tamaño, hiliar derecho de 12mm de diámetro. Adenopatía prevascular aislada, de 12mm Placas calcificadas en el arco aórtico. Espondiloartrosis multisegmentaria, mayor en C7. Imágenes de disminución de densidad aleatoria, que puede corresponder a osteopenia. No observo lesiones óseas traumáticas ni destructivas. No se observa ascitis en los segmentos superiores del abdomen.
Impresión: Cardiomegalia. Aumento de calibre del tronco de la arteria pulmonar. Moderado derrame pleural bilateral. Atelectasia en los lóbulos inferiores asociado al derrame. Moderado derrame pericárdico. Opacidad nodular en el segmento anterior del LSD, inespecífica, con mayor probabilidad residual. Ateromatosis aórtica.